TC de tórax
Hallazgos: Árbol tráqueo-bronquial principal permeable. Tubo traqueal a aproximadamente 7mm de la carina, en posición baja. Múltiples opacidades nodulares pulmonares en ambos campos pulmonares, algunos con opacidad en vidrio esmerilado circundante, asociado a focos de condensación y disminución de volumen pulmonar en el lóbulo medio y ambas bases pulmonares. Grandes vasos mediastínicos de trayecto y calibre normal. Ateromatosis cálcica aórtica y coronaria. No se observa linfonodos mediastínicos aumentados de tamaño. No se observa derrame pleural. Corazón de tamaño normal. Incidentalmente se identifica un nódulo hipodenso de 20mm en el lóbulo tiroides derecho. Espondilosis dorsal.
Impresión diagnóstica: Focos de condensación bibasales y en lóbulo medio, con múltiples opacidades nodulares pulmonares con opacidad en vidrio esmerilado. Considerar proceso inflamatorio-infeccioso o congestivo. Se sugiere controlar. Ateromatosis cálcica aórtica y coronaria. Nódulo hipodenso tiroideo derecho